INFORME DE TC DE TÓRAX

DESCRIPCIÓN DE HALLAZGOS:
Examen técnicamente adecuado, con buena opacificación de la arteria pulmonar y sus ramas. No se observa defectos de llene en el árbol arterial pulmonar compatibles con trombos. Tronco de la arteria pulmonar de 27 mm de diámetro. Corazón de tamaño aumentado, con aumento de grosor de la pared del VI, relación VD/VI < 1. Calcificaciones en arterias coronarias. Aorta torácica de calibre normal, con placas de ateroma calcificadas, así como en el origen de los troncos supraaórticos. Tráquea y bronquios principales permeables. No se observa imágenes de condensación ni nódulos sospechosos. Tenues opacidades en vidrio esmerilado peribroncovasculares en el lóbulo superior derecho y, en menor medida, en el lóbulo medio. No se observa linfonodos mediastínicos aumentados de tamaño. Superficies pleurales sin alteraciones. Derrame pleural leve bilateral. Atelectasias subsegmentarias bilaterales. Esqueleto torácico sin lesiones traumáticas ni infiltrativas evidentes.

IMPRESIÓN:
Examen sin evidencias de tromboembolismo pulmonar. Tenue vidrio esmerilado pulmonar derecho, que puede ser de origen inflamatorio. Mínimo derrame pleural bilateral. Cardiomegalia e hipertrofia ventricular izquierda. Ateromatosis aortocoronaria.